INFORME DE TC DE TÓRAX

HALLAZGOS:
Árbol traqueo-bronquial principal permeable. No se observa focos de condensación ni nódulos sospechosos. Cambios actínicos pulmonares corticales en lóbulo superior derecho y lóbulo medio. Superficie pleural y pericárdica sin alteraciones. Corazón aumentado de tamaño a expensas del VD. Grandes vasos mediastínicos de calibre conservado. El tronco de la arteria pulmonar mide 26 mm. No se observa linfonodos mediastínicos mayores de 10 mm. Tiroides aumentada de tamaño, con nódulos hipodensos bilaterales. Fracturas costales del segundo al quinto arco costales anteriores derechos, con signos de consolidación en evolución, con mínimo desplazamiento de los segmentos óseos. Cambios post tratamiento región mamaria derecha. Nódulo de 13 mm con densidad líquida paravertebral izquierdo, a nivel de T10, que en resonancia de abdomen de 2013 corresponde con lesión quística y que no ha variado significativamente. Pequeña hernia hiatal por deslizamiento.

IMPRESIÓN:
Control Ca de mama sin signos de diseminación torácica. Cardiomegalia. Bocio nodular. Fracturas costales derechas. Lesión quística paravertebral izquierda, estable. Hernia hiatal.